Tomografía computada de tórax
Hallazgos: Ha regresado el foco de condensación del lóbulo superior derecho. Enfisema pulmonar sin variaciones. No se observan nódulos sospechosos. No se observa derrame pleural. Corazón y grandes vasos sin cambios. Linfonodos hiliares y mediastínicos tamaño normal. No se identifican lesiones óseas.
Impresión: Regresión de foco de condensación del lóbulo superior derecho. Enfisema pulmonar.